Descripción de hallazgos: Árbol tráqueo-bronquial principal permeable. Alteración difusa de la arquitectura pulmonar caracterizada por opacidad en vidrio esmerilado, retículo intralobulillar y bronquiectasias por tracción, de con compromiso tanto periférico como peribroncovascular, respeto subpleural y predominio en lóbulos inferiores. No se observa panalización. Leve enfisema paraseptal de lóbulos superiores. No se observa derrame pleural. Corazón de tamaño normal. Pericardio sin alteraciones. Grandes vasos mediastínicos de trayecto y calibre normal. Adenopatía hiliar izquierda de 13 mm y derecha de 9,5 mm. No se observan lesiones infiltrativas óseas.
Impresión diagnóstica: Enfermedad pulmonar difusa fibrosa, con patrón de NSIP. Adenopatías hiliares. Leve enfisema pulmonar.